HALLAZGOS:
Tráquea y bronquios permeables, de calibre conservado. Leve derrame pleural bilateral, mayor a derecha, sin evidencias de engrosamiento pleural. Aumento de atenuación en vidrio esmerilado bilateral, asociado a moderado engrosamiento bronquial este último mayor en los lóbulos inferiores. No se observan nódulos sospechosos. No se observan focos de condensación. Atelectasia basal en relación al derrame pleural. Grandes vasos del mediastino de trayecto normal. Arteriosclerosis aórtica. Aumento de calibre del tronco de la arteria pulmonar, mide 31 mm. Cavidades cardiacas izquierdas prominentes, especialmente la aurícula. No se observa adenopatías hiliares o mediastínics. Linfonodos mediastínicos calcificados. Leve derrame pericárdico. Aplastamiento de cuerpo vertebral dorsal de D6 y proceso destructivo T10 y T11.

IMPRESIÓN:
Derrame pleural bilateral leve. Signos de edema pulmonar intersticial. Las opacidades en vidrio esmerilado pueden estar en el mismo contexto. Leve derrame pericárdico. Aumento de calibre del tronco de la arteria pulmonar. Lesiones óseas compatibles con antecedentes de tuberculosis.